Tomografía computada de tórax

Descripción de hallazgos:
En el territorio vascular pulmonar se observa defecto de llene en arteria para el segmento basal lateral del lóbulo inferior izquierdo. El tronco de la arteria pulmonar principal mide 25 mm. Corazón de tamaño normal. La relación ventrículo derecho-ventrículo izquierdo es menor de uno. Aorta y grandes vasos supraaórticos de configuración y calibre conservado. Tráquea y bronquios permeables, de calibre normal. Leves cambios cicatriciales en los ápices pulmonares. Pequeño foco en vidrio esmerilado periférico en el lóbulo inferior izquierdo que debe corresponder a un pequeño foco de hemorragia y que se relaciona con la región del trombo visible. No se observa derrame pleural.

Impresión diagnóstica:
Signos de tromboembolismo pulmonar segmentario sin signos de sobrecarga ventricular derecha. Pequeño foco de sangramiento o infarto periférico basal izquierdo.